HALLAZGOS:
Árbol traqueo-bronquial principal permeable. Sin imágenes de condensación ni nódulos pulmonares sospechosos. Ascenso del diafragma, con menor volumen de los lóbulos inferiores. Atelectasias subsegmentarias en segmento anterior del LSD, lóbulo medio y língula. Mínimo enfisema centrolobulillar y paraseptal. Derrame pleural laminar bilateral. Corazón de tamaño normal. Engrosamiento difuso del pericardio, sin derrame, con incipientes calcificaciones. Grandes vasos mediastínicos de calibre y trayecto normales. No se observa linfonodos mediastínicos aumentados de tamaño. Esqueleto torácico sin lesiones destructivas ni infiltrativas.

IMPRESIÓN:
Atelectasias bibasales y menor volumen de los lóbulos inferiores, posiblemente en contexto de "pulmón encogido". Derrame pleural laminar bilateral. Engrosamiento pericárdico.